TOMOGRAFÍA COMPUTADA DE TÓRAX
DESCRIPCIÓN DE HALLAZGOS: Árbol tráqueo bronquial principal permeable, con algunas secreciones en tráquea y bronquios principales. Hiperinsuflación de ambos campos pulmonares, secundario a un extenso enfisema panlobulillar con severo compromiso y predominio de lóbulos inferiores, con destrucción de la arquitectura del parénquima pulmonar. Algunas atelectasias subsegmentarias en ambos lóbulos inferiores y língula. Engrosamiento difuso de paredes bronquiales. No se observan focos de condensación. Nódulo de 3 mm en segmento posterior del LSD. Superficies pleurales y pericardio sin alteraciones. Corazón de tamaño conservado. Vasos mediastínicos de calibre y trayecto normales. Linfonodos mediastínicos de tamaño conservado.
IMPRESIÓN DIAGNÓSTICA: Enfisema severo de franco predominio panlobular y en lóbulos inferiores, distribución que plantea déficit de Alfa 1 antitripsina. Enfermedad de vía aérea caracterizada por engrosamiento difuso de paredes bronquiales.